TC de tórax
Hallazgos: Vía aérea central permeable. Pulmones adecuadamente insuflados, sin imagen de condensación. Nódulos de menos de 5 mm en lóbulo inferior izquierdo (IMG:195, 222 SE:6), con características de posibles linfonodos y sin cambios. No observo nuevos nódulos pulmonares. Corazón, vasos del mediastino sin alteraciones. No hay adenopatías mediastínicas. No hay derrame pleural ni pericárdico. Opacidad hipo ventilatoria basal posterior, que se revierte al adquirir en prono. No observo lesión ósea traumática, ni destructiva.
Impresión: Nódulos pulmonares de aspecto benigno, que permanecen estables.